Tomografía computada de tórax
Hallazgos: Árbol tráqueo-bronquial principal permeable. Grandes vasos mediastínicos de trayecto y calibre normal. No se observa imágenes de contusión pulmonar. Densidades reticulares corticales en ambos pulmones, asociadas a bronquiolectasias por tracción y algunas areas de panalización. No se observa predominio en el eje cráneo caudal. No se observa derrame pleural. No se observa linfonodos mediastínicos aumentados de tamaño. Corazón de tamaño normal. Fractura de la segunda y quinta costilla derecha, no desplazadas.
Impresión: Sin evidencias de complicación traumática pulmonar Signos de fibrosis pulmonar cortical. Puede corresponder a una fibrosis pulmonar idiopática o secundaria (colagenopatía, toxicidad a fármacos, enfermedad por inhalación).